HALLAZGOS: Prótesis de aorta ascendente, de calibre y morfología normal. Prótesis valvular. Leve cantidad de líquido periprotésico, residual. No se observan signos de rotura ni disección aórtica. Corazón aumentado difusamente de tamaño. Leve engrosamiento pleural. Circulación vascular pulmonar de aspecto normal. No se observan signos de trombosis. En el parénquima no se visualizan focos de condensación ni derrame pleural. Estructura ósea sin alteraciones significativas.
IMPRESIÓN: Aneurisma de aorta ascendente operado. No se observan signos de complicación actual. Prótesis valvular aórtica. Cardiomegalia.